TC DE TÓRAX

HALLAZGOS:
Examen técnicamente adecuado, con buena opacificación de la arteria pulmonar y sus ramas. Dilatación y defecto de llene en ramas segmentarias de la arteria pulmonar para el segmento anterior y posterior el lóbulo superior derecho, segmento lateral del lóbulo medio y segmento anterior del lóbulo superior izquierdo. Tronco de la arteria pulmonar de 31 mm de diámetro. Cámaras cardiacas de tamaño conservado, con relación VD/VI < 1. No se observan linfonodos mediastínicos aumentados de tamaño. Moderado derrame pleural bilateral, mayor a derecha, asociado a atelectasia parcial de los lóbulos inferiores. Leve derrame pericárdico. Aumento de densidad del tejido adiposo, clips quirúrgicos y suturas metálicas en mediastino. Corazón levemente aumentado de tamaño. Prótesis valvular aórtica. Árbol traqueo-bronquial principal permeable. No se observa condensación. Engrosamiento septal, del plano cisural y del eje peribroncovascular bilateral. Alambres de esternotomía indemnes y continuos. Vía venosa yugular derecha, con su extremo en vena cava superior.

IMPRESIÓN:
Tromboembolismo pulmonar segmentario bilateral, sin signos de sobrecarga de cavidades derecha aguda. Signos de congestión pulmonar. Moderado derrame pleural bilateral, mayor a derecha, asociado a atelectasia parcial de los lóbulos inferiores. Leve derrame pericárdico.